Tomografía computada de tórax
Hallazgos: Árbol traqueo-bronquial principal permeable. Engrosamiento difuso de paredes bronquiales. Marcada disminución de volumen de pulmón izquierdo. Enfermedad pulmonar difusa fibrosante caracterizada por bronquiectasias y bronquiolectasias por tracción y extensa panalización de distribución asimétrica, cuyos quistes han aumentado en tamaño respecto a examen previo, con predominio basal e izquierdo. Opacidades reticulares subpleurales de leve mayor cuantía que en estudio anterior, asociado a algunas opacidades en vidrio esmerilado. También persisten sin cambios algunos focos de condensación periféricos y peribroncovasculares en el pulmón derecho. No se identifica nódulos sospechosos. Material de sutura en el pulmón derecho. No se observa derrame pleural. Pericardio sin alteraciones. Corazón de tamaño aumentado. Tronco de la arteria pulmonar mide 32 mm. Ateromatosis aortica y coronaria. No se observa linfonodos mediastínicos aumentados de tamaño. Esqueleto torácico sin lesiones traumáticas ni infiltrativas evidentes. Espondilosis dorsal.
Impresión diagnóstica: Enfermedad pulmonar difusa fibrosante con leves signos de progresión. Ateromatosis aorto-coronaria. Dilatación de la arteria pulmonar. Cardiomegalia.